INFORME DE TC DE TÓRAX
HALLAZGOS: Árbol tráqueo-bronquial principal permeable. Ateromatosis calcica de la aorta y arterias coronarias. Grandes vasos mediastínicos de trayecto y calibre normal. Pulmones bien insuflados, sin imágenes de condensación. Banda atelectasica asociado a calcificaciones en el segmento posterior del lóbulo superior derecho. Banda atelectasica en los segmentos basales del lóbulo inferior izquierdo. No se observa derrame pleural. No se observa linfonodos mediastínicos aumentados de tamaño. Corazón de tamaño normal.
IMPRESIÓN DIAGNÓSTICA: Bandas pulmonares de aspecto cicatricial. Ateromatosis calcica de la aorta y arterias coronarias.